Hallazgos: Artefactos de movimiento. Árbol tráqueo-bronquial principal permeable. Tubo de traqueostomía bien posicionado, con extremo distal a 32 mm de la carina. Grandes vasos mediastínicos de trayecto y calibre normal. Pulmones bien insuflados, sin imágenes de condensación ni nódulos. Derrame pleural bilateral extenso, mayor a derecha, asociado a focos de condensación atelectásicos bilaterales de ambos lóbulos inferiores y lóbulo medio. Engrosamiento de septos interlobulillares y opacidades en vidrio esmerilado, bilaterales, que pueden estar traduciendo edema. No se observa linfonodos mediastínicos aumentados de tamaño. Cardiomegalia. Prótesis valvular aórtica. Esternotomía con suturas metálicas bien posicionadas. Sonda enteral en esófago, avanzada hacia e abdomen
Impresión diagnóstica: Derrame pleural bilateral extenso con condensaciones atelectásicas asociadas. Cardiomegalia.